Informe de TC de tórax
Descripción de hallazgos: Examen técnicamente adecuado, con buena opacificación de la arteria pulmonar y sus ramas. No se observan defectos de llene en el árbol arterial pulmonar compatibles con trombos. Tronco de la arteria pulmonar de 29 mm de diámetro. Cámaras cardiacas aumentadas de tamaño, con relación VD/VI < 1. Grandes vasos mediastínicos sin alteraciones. Ateromatosis calcica aortica y coronarias. Puentes coronarios. No se observan linfonodos mediastínicos aumentados de tamaño. Arbol tráqueo bronquial principal permeable, con engrosamiento de las paredes bronquiales, mayor en lóbulos inferiores y a izquierda. A derecha se observan nodulos solidos mal definidos de hasta 18 mm, no visibles en estudio previo en segmentos basales del LID. Se asocia ademas alteración de la densidad pulmonar con patron en mosaico. El lóbulo inferior izquierdo presenta menor volumen, densidades lineales e imágenes reticulares de aspecto residual, levemente mayor a estudio previo. Leve enfisema pulmonar centrolobulillar bilateral. Nódulo calcificado de 3 mm en el segmento apical del lóbulo superior derecho, sin cambios. Engrosamiento pleural posterolateral en el lóbulo inferior izquierdo y calcificaciones pleurales derechas de hasta 8 mm. No se observa derrame pleural. Esqueleto torácico sin lesiones traumáticas ni infiltrativas evidentes. Suturas metalicas de esternotomias continuas. En imágenes de abdomen superior se observa bazo aumentado de tamaño hasta 19 cm. En el riñón izquierdo se identifica parcialmente una imagen quística exofítica, con calcificaciones gruesas en su espesor.
Impresión: Examen sin evidencias de tromboembolismo pulmonar. Alteración difusa de la via aerea, mayor que en estudio previo. Nodulos pulmonares de naturaleza indeterminada. Enfisema pulmonar leve. Engrosamiento pleural izquierdo, calcificaciones pleurales derechas y disminucion de volumen del LII. Leve dilatación del tronco de la arteria pulmonar. Cardiomegalia. Ateromatosis calcica aortica y coronarias. Esplenomegalia. Imagen quística renal izquierda parcialmente evaluable por este metodo de estudio.